Informe de TC de tórax

Antecedentes clínicos:
Obs TEP, insuficiencia cardíaca de capacidad funcional IV, edema pulmonar agudo reciente.

Descripción de hallazgos:
Artefacto por movimiento respiratorio, que degrada la calidad de imagen. Adecuado contraste de la arteria pulmonar y sus ramas principales, sin identificarse defectos de llene compatibles con trombos. Tronco de la arteria pulmonar de calibre normal. Corazón aumentado de tamaño a expensas de las aurículas. No se observa derrame pericárdico. Marcapasos en hemitórax izquierdo con electrodo con extremo distal en VD. Aorta torácica de calibre conservado, con placas de ateroma hipodensas. No se observa adenopatías mediastínicas. No se identifica derrame pleural. Vía aérea principal permeable. Engrosamiento bronquial en lóbulos inferiores. No se observa condensaciones. Atelectasias segmentarias bibasales. No se identifica nódulos de aspecto sospechoso. Esqueleto torácico sin lesiones infiltrativas. Nódulos hipodensos renales bilaterales, el mayor exofítico derecha a 37 mm. Leve dilatación de la vía biliar intra y extrahepática. Nódulo de aspecto quístico hepático derecho de 12 mm.

Impresión:
Sin evidencias de tromboembolismo pulmonar. Cardiomegalia, con crecimiento biauricular.